HALLAZGOS:
Árbol traqueo-bronquial principal permeable. Pulmones levemente hipoinsuflados, sin imágenes de condensación. Atelectasia subsegmentaria basal posterior del LID. Pequeño nódulo sólido ovalado de 6 mm en el segmento posterior del LSD. Se observan algunas áreas parenquimatosas con patrón en vidrio esmerilado basales en el contexto de hipoinsuflación Superficies pleurales y pericardio sin alteraciones. Corazón de tamaño normal. Grandes vasos mediastínicos de trayecto y diámetro normales. No se observan linfonodos mediastínicos aumentados de tamaño en este estudio no contrastado. Esqueleto torácico sin lesiones traumáticas ni infiltrativas evidentes. Leve aumento de densidad de planos grasos a nivel supraclavicular derecho, de aspecto edematoso, sin evidenciar colecciones en este estudio.

IMPRESIÓN:
Atelectasia subsegmentaria basal posterior de LID. Nódulo pulmonar sólido de segmento posterior del LSD, de naturaleza indeterminada.